TC de tórax
Hallazgos: Examen técnicamente adecuado, con buena opacificación de la arteria pulmonar y sus ramas. No se observan defectos de llene en el árbol arterial pulmonar compatibles con trombos. Tronco de la arteria pulmonar de 25 mm de diámetro. Cámaras cardiacas de tamaño conservado, con relación VD/VI < 1. Aorta de calibre normal, No se observan adenopatías hiliares ni mesentéricas. Tampoco hay evidencia de derrame pleural o pericárdico. Árbol traqueo-bronquial principal permeable. Pulmones adecuadamente insuflados, sin imágenes de condensación. Esqueleto torácico sin lesiones traumáticas ni destructivas.
Impresión: Examen sin evidencias de tromboembolismo pulmonar.